Hallazgos: Árbol traqueo-bronquial principal permeable. Pulmones sin focos de condensación. Pequeño nódulo calcificado en el lóbulo inferior derecho, benigno. No se observa otros nódulos. Bandas atelectásicas en la língula y en la base izquierda. Superficies pleurales y pericardio sin alteraciones. Corazón de tamaño normal. Grandes vasos mediastínicos de trayecto y calibre normales. No se observan linfonodos mediastínicos aumentados de tamaño. Esqueleto torácico sin lesiones.
Impresión: Examen sin evidencia de diseminación de primario conocido en el tórax.